TC de tórax

Hallazgos:
Árbol traqueo-bronquial principal permeable. Nódulo sólido con broncograma aéreo de 9 mm en el segmento lateral del LM (IM 73). Nódulo adyacente de 3 mm. Nódulo calcificado subpleural de 7 mm en el lateral del LII, benigno. Opacidades lineales basales izquierdas, sugerentes de atelectasias subsegmentarias, asociadas a nódulo calcificado de 3 mm en el segmento anterior del LII (IM113), benigno. Engrosamiento pleural apical bilateral de aspecto residual Pericardio sin alteraciones. Corazón con aumento de tamaño de la aurícula y engrosamiento de la válvula mitral. Grandes vasos mediastínicos de trayecto y calibre normales. El tronco de la arteria pulmonar mide 26 mm. Ateromatosis calcificada de Aorta y de vasos supraaórticos. Algunos linfonodos mediastínicos calcificados. Esqueleto torácico sin lesiones.

Impresión:
Nódulo pulmonar derecho de aspecto indeterminado. Ateromatosis aórtica y de vasos supraaórticos. Crecimiento auricular izquierdo.